TOMOGRAFÍA COMPUTADA DE TÓRAX

HALLAZGOS:
Árbol tráqueo bronquial principal permeable. No se identifican focos de condensación. Nódulos pulmonares sólidos en el segmento ápico posterior del LSI (imagen 101) y segmento superior del LII (imagen 110) de hasta 3 mm, sin cambios significativos. No se observa derrame pleural. Corazón de tamaño normal. No observo derrame pericárdico. Grandes vasos mediastínicos de calibre y trayecto normal. No se identifican adenopatías mediastínicas. No se identifica lesiones óseas torácicas destructivas. Ligero aumento de volumen tiroideo.

IMPRESIÓN DIAGNÓSTICA:
Pequeños nódulos pulmonares de etiología benigna, sin cambios.